Hallazgos: Árbol traqueo-bronquial principal permeable. Pulmones adecuadamente insuflados, sin imágenes de condensación. Tenue patrón de atenuación en mosaico pulmonar bilateral, de predominio en lóbulos inferiores, que se acentúa en adquisiciones en espiración, además las zonas hipodensas presentan disminución del número de estructuras vasculares. Nódulo en vidrio esmerilado de 7 mm en segmento lateral del lóbulo medio (imagen 138, serie 1). Nódulo sólido de 6 mm en segmento basal posterior de lóbulo inferior derecho (imagen 276, serie 1). Bandas atelectásicas en lóbulo superior derecho, lóbulo medio y língula. Superficies pleurales y pericardio sin alteraciones. Corazón de tamaño normal. Leve desviación del septo interauricular hacia la derecha. Grandes vasos mediastínicos de trayecto y calibre normales. El tronco arterial pulmonar mide 28 mm. No se observa linfonodos mediastínicos aumentados de tamaño. Esqueleto torácico sin lesiones traumáticas ni infiltrativas evidentes. Pequeño nódulo de 7 mm en el plano adiposo subcutáneo de la región escapular derecha, inespecífico. la línea placas de ateroma parcialmente calcificadas en aorta descendente.
Impresión: Signos tomográficos de bronquiolitis constrictiva. Nódulo en vidrio esmerilado del lóbulo medio, que se sugiere controlar. Pequeño nódulo sólido del lóbulo inferior derecho de naturaleza indeterminada.